TC de tórax

Descripción de hallazgos:
Vía aérea principal permeable. No se observa imágenes de condensación ni nódulos mayores a 5 mm. Persiste pequeño quiste de aspecto enfisematoso de 11 mm en el segmento basal anteromedial del lóbulo inferior izquierdo (imagen 195), sin cambios significativos. Pequeño aneurisma de 5 mm de rama subsegmentaria basal lateral del lóbulo inferior derecho. Superficies pleurales y pericardio sin alteraciones. Corazón de tamaño normal. Grandes vasos mediastínicos de trayecto y calibre normales. No se observa linfonodos mediastínicos aumentados de tamaño. Esqueleto torácico sin lesiones traumáticas ni infiltrativas evidentes. Pequeñas hernias diafragmáticas posteriores bilaterales, con contenido adiposo. Nódulos tiroideos hipodensos de similar tamaño.

Impresión diagnóstica:
Examen sin evidencia de diseminación intratorácica de primario conocido.